TC de tórax

Hallazgos:
Vía aérea principal permeable. No se observa focos de condensación ni nódulos pulmonares. En particular, ya no es visible el nódulo subsólido del lóbulo inferior izquierdo. Trazas de enfisema centrolobulillar. No se observa derrame pleural. Calcificación extrapleural intercostal inferior izquierda de 5 mm, inespecífica. Grandes vasos mediastínicos permeables y de calibre normal. Corazón de tamaño normal. Las adenopatías cervicales inferiores derechas, mediastínicas e hiliares, así como retroperitoneales persisten sin variaciones significativas de tamaño, el conglomerado subcarinal mide 28 mm. Algunas adenopatías de 5 mm en las cadenas mamarias internas, que tampoco presentan variaciones. No se observa adenopatías axilares. No se observa lesiones óseas destructivas.

Impresión:
Estabilidad de las adenopatías cervicales inferiores, mediastínicas, hiliares y en cadenas mamarias internas. Resolución del nódulo subsólido del lóbulo inferior izquierdo.